Informe de TC de tórax
Hallazgos: Árbol traqueo-bronquial principal permeable. Pulmones adecuadamente insuflados, con panalización de predominio subpleural en lóbulos inferiores mayor hacia las bases y língula. No se observa condensación. Superficies pleurales y pericardio sin alteraciones. Corazón de tamaño normal. Grandes vasos mediastínicos de trayecto y calibre normales. Calcificaciones parietales arco aórtico, aorta descendente y arterias coronarias. Adenopatía hiliar derecha, mide 10 mm en el eje menor.. Disminución de altura y acuñamiento anterior de los cuerpos vertebrales T9 y T8, compatibles con fracturas por insuficiencia.
Impresión diagnóstica: Signos de enfermedad pulmonar intersticial difusa de aspecto crónico con patròn tipo UIP. Fractura por insuficiencia de las vértebras T8 y T9. Ateromatosis de la aorta y arterias coronarias.